TC de tórax
Hallazgos: Aorta torácica de trayecto y calibre habitual en todos sus segmentos, sin imágenes hiperdensas en fase sin contraste sugerentes de hematomas, ni imágenes de disección. Tronco de la arteria pulmonar de 25 mm de diámetro. Restantes grandes vasos mediastínicos de trayecto y calibre habitual. Corazón de tamaño normal. No se observa derrame pericárdico. Linfonodos mediastínicos de tamaño normal. Superficies pleurales sin alteraciones. Árbol traqueo-bronquial principal permeable. Pulmones adecuadamente insuflados, sin imágenes de condensación ni nódulos. Esqueleto torácico sin lesiones de aspecto agresivo. Cálculo de 2 mm en el grupo calicial medio izquierdo, no obstructivo.
Impresión diagnóstica: Estudio de aorta sin hallazgos de significado patológico. Nefrolitiasis izquierda, no obstructiva.